Tomografía computada de tórax

Hallazgos:
Árbol traqueo-bronquial principal permeable, presentan calcificaciones en su pared. Se observa una masa heterogénea, con vasos sanguíneos en su interior, que capta el medio de contraste, localizada en mediastino anterior, lateralizada a derecha, de 61 x 68 x 61mm en sus diámetros transverso, antero-posterior y longitudinal respectivamente. Esta lesión contacta ampliamente con la aurícula derecha, la vena cava superior y la pared torácica, sin evidencias de invasión de estas estructuras. No se observan imágenes de condensación. Moderado infiltrado reticular bibasal en zonas de declive, que pueden estar en contexto de hipoinsuflación. En el segmento posterior del lóbulo superior derecho se identifica un nódulo solido de 2 mm (imagen 55). Superficies pleurales y pericardicas sin alteraciones. No se observan engrosamientos pleurales. Corazón aumentado de tamaño, destacando aumento de tamaño de las auriculas. El tronco de la arteria pulmonar mide 27 mm. Ateromatosis cálcica en relación a los vasos supraaórticos, callado aórtico y arterias coronarias. No se observan linfonodos mediastínicos aumentados de tamaño. Cambios degenerativos en columna de segmentos torácicos. . Marcapaso en región pectoral izquierda, con electrodos en aurícula y ventrículo derecho. Esqueleto torácico sin lesiones.

Impresión:
Masa mediastinica anterior, como primera posibilidad diagnóstica considerar un timoma. Cardiomegalia Pequeño nódulo pulmonar, con mayor probabilidad con hallazgo benigno. Ateromatosis aortocoronaria.